INFORME DE TC DE TÓRAX
DESCRIPCIÓN DE HALLAZGOS: Árbol tráqueo-bronquial principal permeable. No se observan imágenes de condensación. Tenues opacidades en vidrio esmerilado de distribución subpleural a nivel bibasal, de carácter inespecífico. Nódulo redondeado de 3mm, en el segmento posterior de lóbulo superior derecho. No se observa derrame pleural. Grandes vasos mediastínicos de trayecto normal. Dilatación de tronco de arteria pulmonar de hasta 31mm. No se observan linfonodos mediastínicos aumentados de tamaño. Corazón de tamaño normal.
IMPRESIÓN DIAGNÓSTICA: Examen sin evidencia de cuadro inflamatorio pulmonar. Pequeño nódulo pulmonar de naturaleza indeterminada. Discreta dilatación de arteria pulmonar que puede estar en contexto de hipertensión pulmonar.